TC de tórax

Descripción de hallazgos:
Árbol tráqueo-bronquial principal permeable. Pulmones bien insuflados. Bronquiectasias cilíndricas bilaterales, algunas con impactación mucosa de similar cuantía que el examen previo. La condensación del lóbulo medio ha regresado. Se observan opacidades en vidrio esmerilado inespecíficas en la língula y LII. Regresión de las imágenes de árbol en brote basales derechas. Superficies pleurales y pericardio sin alteraciones. Corazón de tamaño normal. Grandes vasos mediastínicos de trayecto y calibre normal. El tronco de la arteria pulmonar mide 25 mm, la aorta ascendente 29 mm y la descendente 22 mm. No se observa linfonodos mediastínicos aumentados de tamaño. Esqueleto óseo torácico sin alteraciones.

Impresión:
Bronquiectasias bilaterales asociadas a impactación mucosa de la vía aérea. Resolución de los focos de condensación pulmonar y signos de bronquiolitis infecciosa. Escasas opacidades en vidrio esmerilado en el pulmón izquierdo inespecífica.